Informe de TC de tórax
Descripción de hallazgos: Tráquea y bronquios principales permeables. Nódulo de 16 mm de diámetro en el segmento superior del LID. Nódulo de 5 mm en el lóbulo medio (imagen 94). Opacidad focal periférica de 9 mm en el segmento anterior del LSD (imagen 80). Atelectasias subsegmentarias en ambos lóbulos inferiores. Bronquiectasias cilíndricas de paredes finas en ambos lóbulos inferiores. Escasas densidades centrolobulillares en lobulo superior derecho y lóbulo medio con aspecto de impactación mucosa de via aérea pequeña Estructuras vasculares mediastínicas de trayecto y calibre normales. Linfonodos subcarinales calcificados. Corazón de tamaño normal. Pericardio fino. Ascenso de la cúpula frénica izquierda.
Impresión diagnóstica: Nodulos pulmonares de naturaleza indeterminada. Ascenso de la cupula diafragmatica izquierda, posiblemente por parálisis frénica. Patología de la via aérea caracterizada por escasas bronquiectasias e imagenes de impactación mucosa de via aérea pequeña.